TC de tórax

Hallazgos:
Árbol traqueobronquial principal permeable. Se observan múltiples focos de aumento de la densidad en vidrio esmerilado en forma parchada con engrosamiento de los septos inter e intralobulillares que presentan patrón en crazy paving de predominio en el lóbulo superior derecho, segmento lateral del lóbulo medio, y lóbulo inferior derecho, No se observan imágenes categóricos de focos de condensación ni masas intrapulmonares. Atelectasia subsegmentaria lingular inferior. Derrame pleural bilateral leve, con predominio a derecha, con densidad líquida. Pericardio sin alteraciones. Corazón de tamaño normal. Extensas calcificaciones coronarias de las arterías DA, circunfleja y derecha. Adenopatías paratraqueales inferiores derechas de hasta 12 mm. No se identifican adenopatías axilares ni supraclaviculares. Placas ateromatosas calcificadas en el origen de arteria subclavia izquierda y de la aorta torácica en su segmento descendente. Dilatación de la aorta ascendente de de hasta 41 por 42 mm. Esqueleto torácico sin lesiones infiltrativas. Lesiones hipodensas en el parénquima hepático, posiblemente quísticas de hasta 13 mm.

Impresión:
Extensos focos parchados de aumento de la densidad del parénquima ulmonar con patrón tipo crazy paving que dentro de sus diagnósticos diferenciales debe considerase inflamatorio - Infeccioso, distress respiratorio agudo, AIP, edema pulmonar y focos de hemorragia alveolar Leve derrame pleural bilateral, mayor a derecha. Ateromatosis aórtica, de vasos supraaórticos y coronaria. Dilatación aneurismática de la aorta ascendente. Quistes hepáticos.